INFORME DE TC DE TÓRAX
HALLAZGOS: Traquea y bronquios permeables y de calibre normal. Secreciones en la traquea. No se observan focos de consolidación ni signos de enfermedad pulmonar intersticial. Nódulo de 7 mm. en el segmento lateral del lóbulo inferior derecho, subpleural. Bandas lineales bilaterales, que pueden corresponder a atelectasias subsegmentarias. Superficies pleurales normales. Grandes vasos de configuración y calibre conservado. El tronco de la arteria pulmonar principal mide 28 mm. Corazón de tamaño normal. Linfonodos mediastínicos sin alteración.
IMPRESIÓN: Bandas atelectásicas bilaterales. Nódulo pulmonar derecho de naturaleza indeterminada.